Hallazgos:
Tráquea y bronquios principales permeables, de calibre normal. Múltiples focos en vidrio esmerilado pan lobares de predominio periféricos, con algunos redondeados. También existen focos de relleno alveolar y condensación hacia las bases pulmonares, mayores en lóbulos medio e inferior izquierdo y en la língula. Corazón de tamaño normal. Pericardio fino, con discreto líquido, no significativo. Superficies pleurales sin alteraciones. Grandes vasos mediastínicos de trayecto y calibre normal. No se observa adenopatías en mediastino. Esqueleto torácico sin lesiones infiltrativas ni traumáticas evidentes.

Impresión:
Hallazgos descritos son altamente sugerentes de neumonía por covid 19.